Tomografía computada de tórax

Descripción de hallazgos:
Adecuado contraste de arteria pulmonar y ramas principales. No se observa defectos de llene sugerentes de trombos. Tronco de la arteria pulmonar mide aproximadamente 29 mm. Corazón globalmente aumentado de tamaño. Aumento de grosor de las paredes del ventrículo izquierdo. Leve cantidad de líquido pericárdico. Aorta torácica de calibre conservado, con algunas placas de ateroma parcialmente calcificadas y en troncos supraaórticos, especialmente en el origen de la arteria subclavia izquierda. Linfonodos mediastínicos de tamaño normal. Condensación y atelectasia parcial de los lóbulos inferiores. Focos de relleno alveolar peribroncovasculares en la língula. Opacidades focales en vidrio esmerilado en la periferia del segmento anterior del lóbulo superior derecho y lateral del lóbulo medio. Algunas densidades nodulares centrolobulillares pulmonares bilaterales. Leve engrosamiento septal y del intersticio axial bilateral. Leve derrame pleural bilateral. No se observa neumotórax. Vesícula biliar sobredistendida, con imagen cálcica hacia el fondo que puede corresponder a cálculo. Asimetría en tamaño renal con riñón derecho de menor tamaño. Lesión focal hipodensa en el cuerpo del páncreas de aproximadamente 18 mm. Imágenes lineales densas en el lumen del cuerpo gástrico. Imágenes erosivas en articulación manubioesternal, posiblemente en contexto de enfermedad de base.

Impresión diagnóstica:
Examen sin evidencias de tromboembolismo pulmonar. Cardiomegalia e hipertrofia ventricular izquierda. Condensación y atelectasia de los lóbulos inferiores y focos de relleno alveolar en língula. Pequeños focos en vidrio esmerilado pulmonares derechos que pudieran ser de origen inflamatorio-infeccioso. Algunos signos de edema intersticial pulmonar. Leve derrame pleural bilateral y leve derrame pericárdico. Ateromatosis cálcica aórtica y de troncos supraaórticos.